TC de tórax

Hallazgos:
Tráquea y bronquios principales permeables. Ocupación completa por contenido hipodenso de bronquios segmentarios y subsegmentarios de la língula, basales del lóbulo inferior derecho y principalmente del lóbulo inferior izquierdo. Focos de condensación mal delimitados y de densidad heterogénea que comprometen los segmentos basales posterior y lateral de los lóbulos inferiores, mayor a izquierda. Algunas densidades mal definidas centrolobulillares en los segmentos posteriores de los lóbulos superiores y superior del lóbulo inferior derecho. Leve enfisema pulmonar paraseptal y centrolobulillar. Atelectasia de aspecto crónico en la língula. No se observa nódulos pulmonares de carácter sospechoso. No se observa neumotórax. Líquido laminar pleural derecho. Algunas calcificaciones gruesas pleurales bilaterales. Grandes vasos mediastínicos de calibre conservado, con calcificaciones parietales en aorta y los vasos supraaórticos. Corazón de tamaño normal. Calcificación del anillo mitral y de las arterias coronarias, no se observa derrame pericárdico. Linfonodos mediastínicos normales. Acentuados cambios degenerativos en columna vertebral y articulación glenohumeral derecha. No se observa fracturas. Nódulo renal hipodenso izquierdo de aspecto quístico.

Impresión:
Neumonía multifocal, sugerente de neumonía aspirativa. Enfisema pulmonar. Ateromatosis aortocoronaria.